Tomografía computada de tórax
Hallazgos: Examen técnicamente adecuado, con buena opacificación de la arteria pulmonar y sus ramas. No se observan defectos de llene en el árbol arterial pulmonar compatibles con trombos. Tronco de la arteria pulmonar de 24 mm de diámetro. Cámaras cardiacas de tamaño conservado, con relación VD/VI < 1. Grandes vasos mediastínicos sin alteraciones. Ateromatosis mixta en aorta. Adenopatía subcarinal de 11 mm. Superficies pleurales y pericardio sin alteraciones. Árbol traqueo-bronquial principal permeable. Extensos focos de vidrio esmerilado con áreas de condensación y retículo en patrón de empedrado, se ubican en todo el lóbulos pulmonares con predominio la periferia. Mayor compromiso en la lóbulos inferiores. Enfisema paraseptal leve en los segmentos apicales de ambos lóbulos superiores. Esqueleto torácico sin lesiones. Espondilosis. Incidentalmente se identifica imagen calcificada dentro de la vesícula, compatible con cálculos.
Impresión diagnóstica: Examen sin evidencias de tromboembolismo pulmonar. Hallazgos descritos son altamente sugerente de neumonía por covid-19. Enfisema paraseptal leve. Adenopatía subcarinal. Ateromatosis aórtica. Colelitiasis.